TC de tórax
Hallazgos: Tráquea y bronquios permeables y de calibre normal. Bandas lineales atelectásicas subsegmentarias en el lóbulo medio y lóbulo inferior derecho. Leve neumotórax derecho. Moderado derrame pleural derecho no hemático. Discreto derrame pleural izquierdo. Grandes vasos de calibre y configuración normal. Corazón de tamaño normal. Vía venosa con extremo en vena innominada. Ascenso gástrico. Escasa cantidad de gas en la zona del ascenso y leve en el mediastino superior adyacente a la anastomosis. Importante enfisema subcutáneo y cervical, mayor en el lado derecho. No se observan colecciones superficiales ni mediastínicas.
Impresión diagnóstica: § Leve neumotórax derecho. § Moderado derrame pleural derecho no hemático. § Ascenso gástrico con escasa cantidad de gas en el mediastino. § Importante enfisema subcutáneo mator en el lado derecho.